Tomografía computada de tórax

Descripción de hallazgos:
Tráquea y bronquios principales permeables. Discreta alteración difusa de la arquitectura pulmonar caracterizada por un fina opacidad reticular sin panal. Quistes aislados sin carácter patológico. Discreta dilatación cilíndrica de bronquios segmentarios basales. Nódulo de 3 mm en lóbulo superior derecho (imagen 42). Pequeñas imágenes de impactación mucosa bronquial. Corazón globalmente aumentado de tamaño. Crecimiento severo de ambas aurículas. No se demostró adenopatías mediastínicas. Calcificación leve del arco aórtico y segmento descendente de la aorta torácica. Calcificación coronaria leve. No se demostró lesiones óseas destructivas. Fenómenos degenerativos de columna dorsal, anterolistesis de vértebras dorsales bajas.

Impresión diagnóstica:
Pequeño nódulo pulmonar de aspecto indeterminado. Cardiomegalia severa. Ateromatosis aortocoronaria. Discreta alteración pulmonar intersticial sin caracteres de especificidad. Leve dilatación bronquiectásica basal según lo descrito.